Tomografía computada de tórax
Hallazgos: Se logra adecuado contraste a nivel de arteria pulmonar y ramas segmentarias. No se observan defectos de llene sugerentes de trombos. Arteria pulmonar a nivel de la bifurcación de calibre normal. Cámaras cardiacas de tamaño normal, sin desviación de septo y con relación VD/VI menor a 1. Árbol tráqueo-bronquial principal permeable. Grandes vasos mediastínicos de trayecto y calibre normal. Pulmones sin imágenes de condensación ni nódulos. No se observa derrame pleural. No se observa linfonodos mediastínicos ni hiliares aumentados de tamaño. Linfonodos axilares, supraclaviculares, cervicales inferiores bilaterales y retrocrurales, todos menores a 10 mm en su eje corto. Pequeño nódulo tiroideo derecho de hasta 5 mm. Reservorio de QMT en región pectoral izquierda. Cambios postquirúrgicos hepáticos. Vía biliar extrahepática dilatada, mide hasta 12 mm, sin factor obstructivo evidente por este método.
Impresión: Examen sin evidencia de tromboembolismo pulmonar. Linfonodos cervicales y axilares aumentados en número, sin cambios significativos respecto a estudio previo. Pequeño nódulo tiroideo derecho sin cambios.